Tomografía computada de tórax
Hallazgos: Examen con artefacto de movimiento, lo que limita parcialmente la evaluación. Vía aérea principal permeable. Tubo traqueal con extremo distal a 19 mm de la carina. Moderada menor densidad del vidrio esmerilado difuso bilateral, con significativa menor extensión del foco de condensación apical derecho. Persisten los focos de condensación en los aspectos posteriores de ambos lóbulos inferiores, con leve menor extensión en el LID, los que se asocian a leve dilatación bronquial. No se ha agregado derrame pleural. Grandes vasos mediastínicos de trayecto y de calibre normal. Tronco de la arteria pulmonar mide 29 mm de diámetro. Catéteres venosos de inserción periférica yugular derecho con extremo distal en aurícula derecha y subclavio izquierdo con extremo distal insinuado en el tronco braquiocefálico izquierdo. Catéter venoso central yugular izquierdo con extremo distal en aurícula derecha. Corazón de tamaño normal, no se observa derrame pericárdico. No se han agregado adenopatías mediastínicas. Ha aparecido una colección con densidad hemática y nivel líquido-líquido en la unión de cuadrantes superiores de la mama izquierda, que mide 29 x 16 mm en sus ejes transverso y antero posterior, asociado a cambios edematosos del tejido adiposo adyacente y pequeños focos satélites. No se observa adenopatías axilares. Nódulo con densidad adiposa en el plano celular subcutáneo de la región prepectoral infraclavicular izquierda de 23 mm, sin cambios. Tiroides de mayor tamaño y contornos globulosos, con nódulo hipodenso izquierdo de 6 mm. Sonda enteral con extremo distal a nivel del antro gástrico. No se observa lesiones óseas de aspecto agresivo.
Impresión: Moderada regresión del compromiso parenquimatoso pulmonar, con persistencia de focos de condensación en lóbulos inferiores con signos de organización. Colección de aspecto hemático mamaria izquierda. Bocio tiroideo, estable. Nódulo graso prepectoral infraclavicular izquierdo, sin cambios. Resto del estudio sin cambios significativos.